Tomografía computada de tórax
Hallazgos: Vía aérea principal permeable. Signos de neumonectomía izquierda. Pulmón derecho sin focos de condensación. Opacidad nodular en el segmento basal lateral del lóbulo inferior derecho entre 8 mm (imagen de 246). Pequeño nódulo de 3 mm en el segmento lateral del lóbulo medio (imagen 165). No se observa derrame pleural. Superficie pleural lisa. Grandes vasos mediastínicos permeables y de calibre normal. Placas de ateroma parcialmente calcificadas aórticas. Corazón aumentado de tamaño. No se observa derrame pericárdico. Linfonodos mediastínicos de tamaño normal, algunos calcificados en la región paratraqueal inferior derecha. Esqueleto torácico sin lesiones destructivas. Incurvación escoliótica de columna dorsal superior de convexidad derecha. Quistes parapiélicos renales izquierdos. Cicatrices renales bilaterales. Divertículos en el segmento visible del colon, sin signos de complicación.
Impresión: Nódulos pulmonares derechos de naturaleza indeterminada. Cardiomegalia. Ateromatosis aórtica.